Descripción de hallazgos:
Tráquea y bronquios principales permeables. Engrosamiento bronquial difuso, con algunas imágenes de impactación mucosa de la vía aérea distal. No se identifican nódulos pulmonares sospechosos. Imágenes de condensación - atelectasia, algunas con tenues calcificaciones, asociado a bronquiectasias y disminución de volumen en lóbulo medio, língula y lóbulos superiores. En estos lóbulos también se identifican pequeños nódulos centrolobulillares, algunos de configuración tipo árbol en brote. Similares nódulos centrolobulillares se ubican en LID, a nivel de la bifurcación de bronquios basales y en segmentos basales posterior y medial. Pequeño foco de relleno alveolar en el segmento superior del lóbulo inferior derecho. Leve derrame pleural izquierdo. Corazón de tamaño normal. No se identifica derrame pericárdico. Calcificaciones en vasos coronarios. Grandes vasos mediastínicos de trayecto y calibre conservado. Ateromatosis de la aorta y de vasos supraaórticos. Trombo adherido parcialmente a la pared de la vena yugular interna derecha que se extiende hasta el tronco venoso izquierdo. Linfonodo subcarinal de 11 mm. No se identifican otros linfonodos mediastínicos mayores 10 mm. Adenopatía en cadena mamaria interna izquierda de 7 mm. Esqueleto torácico sin lesiones de aspecto agresivo evidentes. Sonda enteral cursando a través del esófago con extremo distal infradiafragmático.

Impresión diagnóstica:
Adenopatía en cadena mamaria interna izquierda, de naturaleza indeterminada. Imágenes de condensación - atelectasia y bronquiectasias en las regiones descritas, de aspecto cicatricial. Opacidades nodulares centrolobulillares, que pueden estar en contexto de compromiso inflamatorio crónico de la vía aérea. Pudiera ser de utilidad controlar en caso de considerar un proceso inflamatorio infeccioso agudo agregado. Trombosis parcial de vena yugular interna derecha. Ateromatosis aórtica, coronaria y de vasos supraaórticos.